HALLAZGOS: Árbol tráqueo-bronquial principal permeable. Grandes vasos mediastínicos de trayecto y calibre normal. Corazón de tamaño normal. Pulmones bien insuflados,con aumento de la atenuación en vidrio esmerilado de distribución predominantemente perihiliar, y gravitatorio dependiente. No se observa derrame pleural. No se observa linfonodos mediastínicos aumentados de tamaño. Aumento de tamaño del lóbulo tiroideo derecho.
IMPRESIÓN: Hallazgos descritos son compatibles con edema pulmonar.